TC DE TÓRAX

HALLAZGOS:
Árbol traqueo-bronquial principal permeable. Moderado enfisema centro-acinar y paraseptal de predominio en lóbulos superiores con bulas apicales de hasta 50 mm. Ha aumentado a nivel lingular. Hacia las bases pulmonares las imagenes de enfisema se superponen con densidades reticulares, vidrio esmerilado y bronquiolectasias . El componente de vidrio esmerilado ha disminuido, aumentando los signos de fibrosis (reticulo y bronquiolectasias por tracción). Corazón de tamaño normal. Grandes vasos mediastínicos de trayecto y calibre normales. Ateromatosis cálcica del arco aórtico y de arteria coronaria derecha. Adenopatías paratraqueales derechas e hiliares bilaterales de hasta 12 mm.

IMPRESIÓN DIAGNÓSTICA:
Moderado enfisema centro-acinar y paraseptal. Enfermedad pulmonar intersticial posiblemente asociada a tabaco con progresión del componente de fibrosis. Ateromatosis aortocoronaria.